Informe de TC de tórax

Hallazgos:
Árbol tráqueo-bronquial principal permeable. Grandes vasos mediastínicos de trayecto y calibre normal. Corazón de tamaño normal. Pulmones bien insuflados, sin imágenes de condensación. Pequeña banda atelectásica basal derecha. Nódulo pequeño de 3 mm en segmento basal anteromedial del LII (imagen 95), sin cambios con respecto al previo. No se observa derrame pleural. No se observa linfonodos mediastínicos aumentados de tamaño.

Impresión diagnóstica:
Pequeño nódulo pulmonar izquierdo sin variación al comparar con examen anterior.